HALLAZGOS:
Árbol traqueo-bronquial principal permeable. Engrosamiento de las paredes bronquiales bilateral. Atelectasia del LSD, asociada a bronquiectasias de aspecto cicatricial, sin cambios. Bronquiectasias bilaterales e imágenes de impactación mucosa, sin cambios. Atenuacion parenquimatosa en mosaico. Han aumentado las opacidades parenquimatosas nodulares centrolobulillares en LSI, língula y LII No han aparecido derrame pleural ni neumotórax. Grandes vasos mediastínicos de calibre y trayecto conservados. El tronco de la arteria pulmonar mide 19mm. Corazón de tamaño normal. Linfonodos mediastínicos de similar morfología y tamaño. Nódulo mediastínico de 22mm sin cambios significativos. Suturas metálicas de esternotomía continuas. El resto del estudio no muestra cambios significativos.

IMPRESIÓN:
Bronquiectasias bilaterales sin variaciones significativas. Signos inflamatorios bronquiales y peribronquiales algo más destacado que en estudio previo. Cambios obstructivos de la vía aérea distal. Nódulo de mediastino anterior estable.